TC DE TÓRAX
HALLAZGOS: Árbol traqueo-bronquial principal permeable. Distorsión de la arquitectura pulmonar con elementos de fibrosis caracterizada por retículo intralobulillar subpleural de predominio en lóbulos inferiores asociado a vidrio esmerilado parcheado y bronquiolectasias por tracción, sin imágenes de panalización, de similar extensión que en estudio previo. Engrosamiento septal bilateral, predominante en los segmentos anteriores de los lóbulos superiores, ya presente en examen previo. Han aparecido focos de relleno alveolar peribroncovascular en los lóbulos superiores. No se identifica derrame pleural. Corazón de tamaño normal. Pericardio sin alteraciones. Grandes vasos mediastínicos de trayecto y calibre normales. Ateromatosis aórtica. Disminución de tamaño de las adenopatías mediastínicas e hiliares visibles en estudio previo. No se observa linfonodos mediastínicos mayores a 10 mm. Esqueleto torácico sin lesiones. Cambios degenerativos de la columna dorsal. Reservorio de quimioterapia pectoral derecho, con extremo distal en vena cava superior.
IMPRESIÓN: Signos de enfermedad pulmonar difusa con elementos de fibrosis, similar a estudio previo. Focos de relleno alveolar bilaterales, inespecíficos, pudieran ser de origen inflamatorio o traducir áreas de neumonía organizada. Engrosamiento septal bilateral que puede corresponder a linfangitis. Disminución de tamaño de las adenopatías hiliares y mediastínicas. Ateromatosis aórtica.